Descripción de hallazgos:
Vía aérea principal permeable. Opacidades de relleno alveolar que comprometen gran parte del lóbulo superior derecho, de distribución algo heterogénea, con áreas interpuestas de parénquima pulmonar respetado. Atelectasias subsegmentarias en el lóbulo inferior izquierdo. Leve derrame pleural derecho asociado a atelectasia parcial del lóbulo inferior ipsilateral. No se observa derrame pleural a izquierda. No se observa neumotórax. Grandes vasos mediastínicos de calibre conservado, con extensas placas de ateroma parietales calcificadas aórticas y en troncos supraaórticos. Corazón aumentado de tamaño. Calcificaciones en arterias coronarias. Linfonodos mediastínicos aumentados de tamaño. Tiroides difusamente aumentado de tamaño, con pequeñas imágenes nodulares hipodensas. Colelitiasis.

Impresión diagnóstica:
Focos de relleno alveolar del lóbulo superior derecho. Leve derrame pleural derecho asociado a atelectasia pasiva del lóbulo inferior. Ateromatosis cálcica aórtica, de troncos supraaórticos y arterias coronarias. Cardiomegalia. Bocio multinodular. Colelitiasis.